TC de tórax

Descripción de hallazgos:
Examen con artefacto de movimiento en las bases y buena opacificación de la arteria pulmonar y sus ramas. Defecto de llenado parcial central en la bifurcación de la ramas para el lóbulo superior izquierdo, con extensión en la rama para el segmento apicoposterior, compatible con trombo agudo ya visualizado en estudio previo. No se observan otros defectos de llenado. Tronco de la arteria pulmonar dilatado, mide 37 mm de diámetro, ya presente en el examen de ingreso del 15 de mayo. Cámaras cardiacas de tamaño conservado, con relación VD/VI < 1. No se observa derrame pericárdico. Restantes grandes vasos mediastínicos de trayecto y calibre normales. Catéter venoso central periférico derecho con extremo distal en vena cava superior y otro izquierdo con extremo distal en tronco braquiocefálico ipsilateral. No se observaron adenopatías. Resolución del derrame pleural derecho observado en estudio previo. Árbol traqueo-bronquial principal permeable. Se ha retirado el tubo endotraqueal. Pulmones hipoinsuflados. Resolución de los focos de condensación - atelectasia de los lóbulos inferiores, persistiendo pequeñas condensaciones basales posteriores derechas. Persisten las opacidades en vidrio esmerilado y algunas condensantes parcheadas principalmente peribroncovasculares visualizadas en los lóbulos superiores y medio. Esqueleto torácico sin lesiones traumáticas ni infiltrativas evidentes. Sonda enteral con extremo distal infradiafragmático.

Impresión:
Tromboembolismo pulmonar agudo lobar y segmentario en el lóbulo superior izquierdo, ya conocido. Dilatación de la arteria pulmonar sugerente de hipertensión pulmonar. Resolución de las condensaciones - atelectasias de los lóbulos inferiores, con persistencia de las opacidades pulmonares de los demás lóbulos. Resolución del derrame pleural derecho. Resto del estudio sin variaciones significativas.